Hallazgos:
Traquea y bronquios principales permeables. Nódulo en vidrio esmerilado del lóbulo superior izquierdo, que mide 5 mm y ha permanecido estable comparado con estudio previo. No observo nuevos nódulos. En el mediastino no hay masas ni adenopatías. Corazón y vasos mediastínicos de calibre y trayecto normal. No hay derrame pleural ni pericárdico. En la tiroides se observa un nódulo parcialmente calcificado en la unión del istmo con el lóbulo tiroideo izquierdo, que mide 32 mm.

Impresión:
Nódulo en vidrio esmerilado pulmonar estable. Nódulo tiroideo parcialmente calcificado que se sugiere caracterizar dirigidamente con ultrasonido.